TOMOGRAFÍA COMPUTADA DE TÓRAX
HALLAZGOS: Se obtuvo buena representación del tronco y las ramas de la arteria pulmonar. No se observan defectos de llenado sugerentes de trombos. Calibre del tronco de la arteria pulmonar alcanza 2,3 cm. La relación entre el diámetro del ventrículo derecho y el ventrículo izquierdo es menor a 1. Corazón de tamaño normal. No se observa derrame pericárdico. No se observan adenopatías mediastínicas mayores de 10 mm. Atelectasia basales sub segmentarias bilaterales, algo mayor a izquierda. Derrame pleural de leve cuantía en forma bilateral. El calibre de las arterias bronquiales se encuentra dentro de lo normal. Vía venosa central ingresando por vena sub clavia derecha, con extremo en cava superior. Tubo endotraquial a 2.3 cm de la carina aproximadamente.
IMPRESIÓN DIAGNÓSTICA: Examen negativo para TEP. Atelectasias subsegmentarias bilaterales, asociadas a leve cantidad de derrame pleural bilateral.